Tomografía computada de tórax

Hallazgos:
Árbol traqueo-bronquial principal permeable. No se observa imágenes de condensación ni nódulos sospechosos. Superficies pleurales y pericardio sin alteraciones. Corazón de tamaño normal. Grandes vasos mediastínicos de trayecto y calibre normales. No se observa linfonodos mediastínicos aumentados de tamaño. Adenopatías axilares bilaterales, la de mayor tamaño a derecha mide 34 x 20 mm y algunas presentan morfología redondeada. Esqueleto torácico sin lesiones traumáticas ni destructivas.

Impresión diagnóstica:
Adenopatías axilares bilaterales.